Informe de TC de tórax
Hallazgos: Árbol traqueo-bronquial principal permeable. Pulmones con pequeña opacidad de vidrio esmerilado en el segmento apicoposterior del lóbulo superior izquierdo y segmento apical del lóbulo inferior izquierdo, que podría corresponder a contusión pulmonar. Retículo subpleural asociado a tenue vidrio esmerilado en ambos segmentos basales de los lóbulos inferiores, que puede ser secundario a hipoinsuflación. No se identifica derrame pleural ni pericárdico. Corazón de tamaño normal. Grandes vasos mediastínicos de trayecto y calibre normales. No se observan linfonodos mediastínicos aumentados de tamaño. Esqueleto torácico sin lesiones traumáticas ni destructivas.
Impresión: Pequeñas opacidades en vidrio esmerilado del lóbulo inferior y lóbulo superior izquierdos, que podría corresponder a pequeñas contusiones pulmonares.